Tomografía computada de tórax

Descripción de hallazgos:
Árbol tráqueo-bronquial principal permeable. Pulmones sin imágenes de condensación. Pequeña opacidad en vidrio esmerilado focal en el segmento posterior del lóbulo inferior derecho inespecífica. Nódulo redondeado de 8 mm subpleural con base ancha en la pleura, en el segmento superior del lóbulo inferior izquierdo, que puede corresponder a un linfonodo. Atelectasia subsegmentaria lingular. No se observa derrame pleural. No se observa linfonodos mediastínicos aumentados de tamaño. Corazón de tamaño normal. Grandes vasos mediastínicos de trayecto y calibre normal.

Impresión:
Examen sin hallazgos significativos.